Informe de TC de tórax

Descripción de hallazgos:
Árbol traqueo bronquial principal permeable. No se observan imágenes de condensación, derrame pleural ni neumotórax. No se observan nódulos pulmonares de aspecto sospechoso. La aorta ascendente mide 44 mm y el tronco de la arteria pulmonar mide 32 mm. Corazón de tamaño normal. Pericardio fino. Calcificaciones coronarias. No se observan linfonodos mediastínicos aumentados de tamaño. Esqueleto óseo torácico sin lesiones.

Impresión:
Examen sin hallazgos de diseminación pulmonar. Dilatación de la aorta ascendente. Ateromatosis coronaria.